DESCRIPCIÓN DE HALLAZGOS:
Ascenso del hemidiafragma derecho. Vía aérea principal permeable. Se ha retirado tubo traqueal. Extensos focos de condensación que comprometen el lóbulo superior derecho y los lóbulos inferiores, y en menor medida, los lóbulos superior izquierdo y medio, con un leve aumento a nivel de lóbulo superior izquierdo, estabilidad del resto de focos. Leve derrame pleural bilateral, no visible en estudio previo. Grandes vasos mediastínicos de calibre conservado. Calcificaciones parietales aórticas. Corazón de tamaño conservado. No se observa derrame pericárdico. Linfonodos mediastínicos de tamaño normal. Sonda enteral avanzada a abdomen. Catéter yugular derecho con extremo distal en vena cava superior. Imagen ovalada bien delimitada con densidad de tejido adiposo en el espesor del músculo recto abdominal derecho, de estirpe lipomatosa ya descrita. Esqueleto torácico sin lesiones destructivas.

IMPRESIÓN:
Control neumonía multifocal, con leve incremento de condensación a nivel de lóbulo superior izquierdo. Leve derrame pleural bilateral, no visible en estudio previo. Resto del examen sin variación.